Tomografía computada de tórax
Descripción de hallazgos: Árbol traqueo-bronquial principal permeable. Mínima secreción traqueal. No se observa imágenes de condensación ni nódulos mayores de 4 mm. Nódulos calcificados menores de 3 mm en segmentos basales izquierdos, benignos. Superficie pleural y pericardio sin alteraciones. Corazón de tamaño normal. Grandes vasos mediastínicos de calibre y trayecto conservados. Placas mixtas en el arco aórtico. No se observa linfonodos mediastínicos ni axilares aumentados de tamaño. Disminución difusa de la densidad ósea. No se observa lesiones infiltrativas evidentes. Nódulos tiroideos hipodensos de hasta 8 mm.
Impresión diagnóstica: Examen sin evidencia de diseminación intratorácica de primario conocido. Leve ateromatosis aòrtica.